Informe de TC de tórax

Hallazgos:
Árbol traqueo-bronquial principal permeable. Pulmones adecuadamente insuflados, sin imágenes de condensación ni nódulos sospechosos. Pequeño nódulo de 4 mm en el segmento anterior de lóbulo superior izquierdo, inespecífico. Superficies pleurales y pericardio sin alteraciones. Corazón de tamaño normal. Como variante anatómica la arteria subclavia derecha tiene origen aberrante, con trayecto retroesofágico. Grandes vasos mediastínicos de calibre normal. No se observa linfonodos mediastínicos aumentados de tamaño. Tiroides de tamaño conservado, con pequeños nódulos hipodensos izquierdos, el mayor de 6mm. No se observa lesiones óseas destructivas.

Impresión diagnóstica:
Pequeños nódulos tiroideos izquierdos.